TOMOGRAFÍA COMPUTADA DE TÓRAX

DESCRIPCIÓN DE HALLAZGOS:
TAC DE TORAX: Se comparan los nódulos pulmonares medidos en examen previo. Nódulo del segmento lingular superior de 2,5 cm : sin cambios Nódulo segmento apicoposterior del lóbulo superior izquierdo de 11 mm: sin cambios. Nódulo del segmento basal lateral del lobulo inferior izquierdo de 1,57 cm: sin cambios. Nódulo del segmento basal lateral del lobulo inferior izquierdo de 2 cm : sin cambios. Nódulo del segmento basal medial del lobulo inferior derecho de 1,6 cm : sin cambios. Nódulo del segmento basal anterior del lóbulo inferior derecho de 1,7 cm : sin cambios Nódulo del segmento lateral del lobulo medio de 1, 6 cm : sin cambios Nódulo del segmento medial del lóbulo medio de 1,7 cm, sin cambios. Nódulo del segmento posterior del lóbulo superior derecho de 1,5 cm : sin cambios. Adenopatía mediastínica prevascular de 2,2 cm: sin cambios. Árbol traqueobronquial permeable. Placas calcificadas en las paredes aorticas. Cámaras cardíacas de tamaño normal.